TC de tórax

Hallazgos:
Tráquea y grandes bronquios permeables, de calibre normal. Parénquima pulmonar adecuadamente insuflado, presentando moderado enfisema de distribución preferente centrolobulillar, homogénea. No observo alteración de la pleura, ni pericardio. Corazón y vasos mediastínicos de calibre y trayecto normal. No hay adenopatías hiliares ni mediastínicas. En el esqueleto torácico no hay lesiones destructivas. En la imagen de abdomen superior se reconoce divertículos no complicados del colon.

Impresión:
Moderado enfisema pulmonar. Diverticulosis de colon.